Informe de TC de tórax

Descripción de hallazgos:
Arbol tráqueo bronquial principal permeable. La arteria para los segmentos basales del LID presenta signos de suboclusión. Ha disminuido el componente inflamatorio de la pared arterial al comparar con examen previo. El parénquima presenta opacidades en banda de aspecto cicatricial y han regresado casi completamente los focos de relleno alveolar, sólo se visualizan dos imágenes pseudonodulares posteriores menores de 10 mm. A izquierda se observan escasas opacidades nodulares mal delimitadas y pequeñas. No se observa derrame pleural Ha disminuido el engrosamiento de la pared arterial en aorta y troncos supra-aorticos con mejoría en el calibre luminal. No hay compromiso visible de las arterias coronarias. Dilatación de arterias bronquiales. No se observa linfonodos mediastínicos aumentados de tamaño. Corazón de tamaño normal. Pericardio sin alteraciones. Esqueleto torácico sin evidencias de lesión destructiva.

Impresión diagnóstica:
Estenosis de arteria para segmentos basales del LID. Opacidades nodulares basales que posiblemente corresponden a manifestación de su vasculitis. Disminución del compromiso inflamatorio de la aorta y troncos supra-aorticos. Dilatación de arterias bronquiales.